Tomografía computada de tórax
Descripción de hallazgos: Árbol traqueo-bronquial principal permeable. Áreas parcheadas de vidrio esmerilado en todo los lóbulos de predominio periférico y a derecha, algunas de ellas asociadas a pequeños focos de condensación. No se identifican nódulos sospechosos. Superficies pleurales y pericardio sin alteraciones. Corazón de tamaño normal. Grandes vasos mediastínicos de trayecto y calibre normales. No se observan linfonodos mediastínicos aumentados de tamaño. Esqueleto torácico sin lesiones de aspecto agresivo.
Impresión: Los hallazgos descritos son altamente sugerentes de neumonía COVID-19.